Descripción de hallazgos:
Árbol traqueo-bronquial principal permeable. No se observa focos de condensación ni nódulos sospechosos. No se observa derrame pleural Corazón tamaño normal. Superficie pericárdica sin alteraciones. Grandes vasos mediastínicos de calibre y trayecto conservados. No se observan adenopatías mediastínicas. Reservorio de quimioterapia pectoral derecho con extremo distal de catéter en vena cava superior. No se observa lesiones óseas infiltrativas en el esqueleto torácico. Esclerosis de la plataforma inferior de T6, sin cambios.

Impresión diagnóstica:
Examen sin hallazgos de significado patológico.